INFORME DE TC DE TÓRAX

DESCRIPCIÓN DE HALLAZGOS:
Vía aérea principal permeable. Pequeño traqueocele postero lateral derecho. Bronquioloectasia aislada en segmento basal posterior del lóbulo inferior izquierdo. No se observa focos de condensación ni nódulos pulmonares sospechosos. Tenues densidades lineales en el segmento apical del lóbulo superior derecho. Grandes vasos mediastínicos permeables y de calibre conservado. Corazón de tamaño normal. Linfonodos mediastíniccos de tamaño normal. Tiroides de parénquima heterogéneo, con algunos nódulos hipodensos bilaterales. Esqueleto torácico sin lesiones destructivas. Calcificaciones en arterias coronarias.

IMPRESIÓN:
Nódulos tiroideos.